TC DE TÓRAX

Antecedentes clínicos de Ca de colon etapa IV oligometastásico resecado. Se dispone de tomografía computada de julio del 2018 para comparar. Hallazgos. Tráquea y bronquios de calibre normal, permeables. Sutura en el lóbulo superior izquierdo asociado a bandas cicatriciales. Nódulos de 4 y 3 mm los segmentos superior y basal lateral del lóbulo inferior derecho (imagen 120 y 140), que no han variado respecto del control previo. No se han agregado lesiones nodulares pulmonares ni áreas de condensación. No se observa derrame pleural. Corazón de tamaño normal. Arteria pulmonar de calibre normal. Aorta calibre y trayecto normales. Tiroides con aumento de tamaño del lóbulo derecho, por presencia de nódulos. Pequeña hernia hiatal sin variación. No se han agregado lesiones óseas destructivas. Reservorio de quimioterapia pectoral derecho, con extremo de catéter en aurícula derecha.

IMPRESIÓN:
Nódulos pulmonares en lóbulo inferior derecho, estables. Bocio nodular. Pequeña hernia hiatal.